Tomografía computada de tórax
Hallazgos: Vía aérea principal permeable. No se observa imágenes de condensación. No se observan nódulos pulmonares mayores de 3 mm. No se observa derrame pleural ni neumotórax. Grandes vasos mediastínicos de trayecto y de calibre normal, con algunas placas de ateroma calcificadas en troncos supra aórticos. Corazón de tamaño normal. Leve engrosamiento percárdico. No se identifican linfonodos mediastínicos ni hiliares mayores de 10 mm.
Impresión diagnóstica: Examen sin hallazgos significativos.